Hallazgos: Tráquea y bronquios: permeables, sin alteraciones. Parénquima: no se observan focos de condensación, ni nódulos sospechosos. Pleura: no se observan derrame ni neumotórax. Vasos mediastínicos: de calibre y trayecto normal. El tronco de la arteria pulmonar mide 25 mm. Corazón y pericardio: sin alteraciones. Esófago: sin alteraciones. Linfonodos mediastínicos: no se observan linfonodos de tamaño aumentado. Estructura ósea: imagen hipodensa en el cuerpo vertebral de T12, sin cambios en relación a estudio previo. Pared torácica: sin alteraciones.
Impresión diagnóstica: Examen sin evidencia de diseminación torácica.